Informe de TC de tórax
Descripción de hallazgos: Estenosis traqueal extrínseca a nivel de la unión de sus segmentos cervical y torácico que determina un área luminal menor a 1 cm2, por una masa tiroidea parcialmente calcificada lateralizada a izquierda, lobulada de hasta 69 mm de diámetro, de aspecto neoplásico. Conglomerado de adenopatías paratraqueales superiores y prevasculares (estaciones 2 y 3) que miden hasta 41 mm. Se observan tambien linfonodos paratraqueales superiores e inferiores derechas de hasta 7 mm. Parénquima pulmonar sin imágenes de condensación. Pequeños nódulos de 3 mm o menos. Nódulo sólido de 5 mm en el segmento basal posterior del LID, de aspecto indeterminado. Corazón de tamaño normal. Pericardio sin alteraciones. Grandes vasos mediastínicos de trayecto y calibre normales. Calcificaciones parietales de aorta y sus ramas coronarias. No se observa derrame pleural. Dilatación difusa del esófago torácico hasta 30 mm, con abundante contenido hidroaéreo en su interior. Esqueleto torácico sin lesiones destructivas.
Impresión: Masa tiroidea neoplásica. Estenosis traqueal extrínseca por lesión tumoral tiroidea. Adenopatías mediastínicas. Nódulos pulmonares de naturaleza indeterminada. Ateromatosis calcificada aortocoronaria